TC de tórax

Hallazgos:
Árbol tráqueo-bronquial principal permeable. Bandas atelectasicas bibasales. No se observa focos de condensación. Dos nódulos menores de 3 mm en el lobulo inferior izquierdo. No se observa derrame pleural. Grandes vasos mediastínicos de trayecto y calibre normal. No se observa linfonodos mediastínicos aumentados de tamaño. Corazón de tamaño normal.

Impresión:
Pequeños nódulos en el lobulo inferior izquierdo de naturaleza indeterminada.